Tomografía computada de tórax
Hallazgos: Árbol traqueo bronquial principal permeable. Opacidades reticulares bilaterales asociadas a panal y bronquiectasias por tracción de predominio periférico y gradiente ápico basal, sin cambios con respecto a estudio previo. Opacidades en vidrio esmerilado de distribución parcheada de predominio bibasal que pueden corresponder a un proceso inflamatorio-infeccioso sobreagregado. No se observan condensaciones ni nódulos mayores a 4 mm. Superficies pleurales y pericardio sin alteraciones. Corazón de tamaño normal. Grandes vasos mediastínicos de calibre y trayecto normales. No se observan linfonodos mediastínicos aumentados de tamaño. Esqueleto torácico sin lesiones. Hernia hiatal por deslizamiento. Calcificaciones retroperitoneales, que pueden corresponder a linfonodos calcificados.
Impresión diagnóstica: Enfermedad pulmonar difusa, con patrón consistente UIP, sin cambios significativos respecto a estudio previo. Vidrio esmerilado de predominio bibasal que puede corresponder a un proceso inflamatorio-infeccioso. Hernia hiatal por deslizamiento. Tenue ateromatosis cálcica en el aspecto inferior del arco aórtico.